TC DE TÓRAX
DESCRIPCIÓN DE HALLAZGOS: Defecto de llene en arteria para el lóbulo superior derecho, arteria interlobar y la bifurcación en las arterias para los segmentos medial y lateral del lóbulo medio. El tronco de la arteria pulmonar principal mide 27 mm. Corazón de tamaño normal. Gruesas calcificaciones en el anillo de la válvula mitral. La relación ventrículo derecho-ventrículo izquierdo es menor de 1. Placas de calcio en aorta y arterias coronarias. Opacidades lineales irregulares periféricas asociadas a panalización y bronquiectasias por tracción compatibles con una enfermedad pulmonar intersticial fibrosa que predomina levemente en las regiones inferiores. Escasas imágenes de enfisema paraseptal. No se observan nódulos pulmonares. Linfonodos mediastínicos levemente aumentados de tamaño, algunos de ellos con calcificaciones gruesas. Traqueocele derecho.
IMPRESIÓN: · Hallazgos compatibles con tromboembolismo pulmonar. · No se observan signos de sobrecarga ventricular derecha. · Ateromatosis aórtica y de arterias coronarias. · Enfermedad pulmonar intersticial fibrosa con características de UIP. · Leve enfisema paraseptal.